TOMOGRAFÍA COMPUTADA DE TÓRAX

HALLAZGOS:
Tráquea y bronquios permeables. Los nódulos pulmonares visualizados en estudio previo no presentan cambios. El mayor de ellos se ubica en el lóbulo superior izquierdo, mide 10 mm. No han aparecido nuevos nódulos. Persisten las opacidades lineales que corresponder a bandas atelectásicas-cicatriciales, sin variaciones. No se observan focos de condensación. No se observa derrame pleural. Engrosamiento del hemidiafragma derecho sin cambios. Grandes vasos mediastínicos y corazón sin alteraciones. Han aumentado de tamaño algunas adenopatías mediastínicas por ejemplo la subaórtica media 6 mm ahora mide 15 mm, la subcarinal media 12 mm ahora 15 mm. No se observan lesiones óseas destructivas.

IMPRESIÓN:
Nódulos pulmonares sin cambios significativos respecto con estudio anterior. Aumento de tamaño de las adenopatías mediastínicas.